INFORME DE TC DE TÓRAX

HALLAZGOS:
Árbol traqueo bronquial principal permeable. Atelectasia cicatricial del lóbulo inferior izquierdo, con abundante bronquiectasias quísticas y varicosas que reemplazan el parénquima en su totalidad a este nivel, de similar característica que estudio previo. Se observan algunas bronquiectasias varicosas y quísticas en segmento lingular, sin cambios. No se observan imágenes de condensación. Disminución de la atenuación en el lóbulo superior izquierdo con aspecto de una bronquiolitis constrictiva. El nódulo de 4 mm observado en el segmento basal medial del LID, ya no se observa. Superficie pleural y pericardio sin alteraciones. Corazón de tamaño normal. Arteria pulmonar de calibre normal, mide 20 mm. de diámetro. Ateromatosis cálcica aórtica. Grandes vasos mediastínicos de trayecto y calibre normal. No se observan linfonodos mediastínicos aumentados de tamaño. Esqueleto óseo sin lesiones óseas traumáticas ni destructivas.

IMPRESIÓN:
Atelectasia cicatricial completa del lóbulo inferior izquierdo. Bronquiectasias quísticas y varicosas del lóbulo inferior izquierdo y segmento lingular del lóbulo superior izquierdo. Bronquiolitis constrictiva en el lóbulo superior izquierdo.